TOMOGRAFÍA COMPUTADA DE TÓRAX

DESCRIPCIÓN DE HALLAZGOS:
Árbol traqueo-bronquial principal permeable. Foco de condensación segmento apicoposterior del LSI, con dilatación y distorsión de las estructuras bronquiales en su interior. Opacidades reticulares intralobulillares y en vidrio esmerilado de predominio basal, con distribución periférica en los lóbulos superiores, y central y periferica en las bases, asociado a bronquiectasias por tracción lo que indica fibrosis. No se observa panalización. Superficies pleurales sin alteraciones. Corazón de tamaño normal. Pericardio sin alteraciones. Grandes vasos mediastínicos de trayecto normales. Tronco de arteria pulmonar mide 31 mm. Linfonodos calcificados mediastínicos periaorticos, pretraqueales e hiliares. Esqueleto torácico sin lesiones.

IMPRESIÓN DIAGNÓSTICA:
Signos de enfermedad pulmonar intersticial con elementos de fibrosis. Puede corresponder a una neumonia intersticial no específica ( NSIP ) en cuyo caso debe considerarse la posibilidad de enfermedad del tejido conectivo, toxicidad por drogas o neumonitis por hipersensibilidad. Menos probable un patrón atípico de neumonia intersticial usual ( UIP). Foco de condensación en LSI, con signos sugerentes de organización (bronquios distorsionados y dilatados) Linfonodos mediastínicos calcificados. Dilatación del tronco de la arteria pulmonar. En el contexto de enfermedad pulmonar intersticial su valor predicativo de hipertensión pulmonar es bajo.